TOMOGRAFÍA COMPUTADA DE TÓRAX
HALLAZGOS: Árbol traqueo-bronquial principal permeable. Hemidiafragma derecho ascendido. Persisten opacidades pulmonares de relleno alveolar parcheadas y vidrio esmerilado, principalmente periféricas y peribroncovasculares en todos los lóbulos pulmonares, algo mayor a derecha, sin cambios significativos respecto a estudio previo. Se asocian algunas bonquiectasias y bronquielectasias por tracción en lóbulo medio y lóbulos inferior y algunas imágenes nodulares mal definidas en lóbulos superiores, también sin cambios. No se observa nódulos sospechosos. Superficies pleurales sin alteraciones. Corazón de tamaño normal. Leve cantidad de líquido pericárdico, menor que en examen previo. Tronco arterial pulmonar mide 29 mm. Placas ateromatosas calcificadas en arco y aorta descendente, arterias subclavia y carótida común izquierdas y tronco arterial braquicefálico. Catéter venoso subclavio izquierdo con extremo distal en vena cava superior. No se observa adenopatías mediastínicas. Esqueleto torácico sin lesiones traumáticas ni infiltrativas evidentes. Pequeñas lesiones focales hepáticas hipodensas, la mayor en el lóbulo derecho de 13 mm.
IMPRESIÓN: Control de enfermedad pulmonar difusa con algunos elementos de fibrosis, inconsistente con UIP, que puede corresponder a daño por drogas, sin cambios. Ateromatosis aórtica.